Hallazgos:
Árbol traqueo bronquial principal permeable. Distorsión con áreas de estenosis de los lúmenes de los bronquios en el nivel lobar, lo que es más evidente a derecha, se asocia a densidad no homogénea del parénquima, con áreas extensas de disminución de la atenuación asociado a menor densidad vascular, y algunas áreas de enfisema, mayor a derecha. No observo masas pulmonares. Atelectasia pasiva en segmentos basales de ambos lóbulos inferiores, a derecha se observa ocupación mucosa de lúmenes bronquiales. Derrame pleural bilateral de leve cuantía, mayor a derecha, donde alcanza un espesor de 2.9 cm, siendo a izquierda de 1.4 cm. La aorta torácica de calibre normal. La arteria pulmonar se ve dilatada hasta 3.3 cm, sin presentar defectos de llene. Corazón aumentado de tamaño en forma global. El ventrículo izquierdo tiene un diámetro de 6 cm. Gruesa calcificación del anillo valvular mitral. Reflujo del medio de contraste hacia las venas hepáticas lo que indica insuficiencia de la válvula tricúspide. La aorta presenta ateroma calcificado parcialmente en el arco y la aorta descendente. Adenopatías mediastínicas no confluentes, de hasta 10 mm de diámetro mayor, de distribución paratraqueal superior e inferior, aorto pulmonar-hilio pulmonar derecho. Derrame pericárdico laminar. Los cortes abdominales muestran una lesión hipodensa hepática que debe corresponder a un quiste en el lóbulo izquierdo de unos 10 mm.

Impresión diagnóstica:
Sin evidencia de masa pulmonar ni focos de consolidación sospechoso de neumonia organizada en este estudio. Atelectasia bibasal, con fenómenos de impactación mucosa derecha. Derrame bilateral de leve cuantía. Cardiomegalia. Insuficiencia tricúspide. Distorsión macroscópica de la vía aérea opacidad pulmonar en mosaico sugerente de bronquiolitis obliterativa.